TOMOGRAFÍA COMPUTADA DE TÓRAX

DESCRIPCIÓN DE HALLAZGOS:
Árbol traqueo-bronquial principal permeable. Bandas parenquimatosas retráctiles con algunas bronquiectasias por tracción en el LSD y LID. En pulmón izquierdo, en LSI, segmento ápico-posterior, se observa un nódulo de 2 mm calcificado (imagen 49). En LSI, segmento anterior se observa nódulo en vidrio esmerilado de 3 mm, sin cambios. (imagen 85). En pulmón derecho el segmento superior del LID, presenta nódulo de 3mm, sin cambios (imagen 157). Opacidades nodulares de bordes irregulares de hasta 10 mm en el LM y segmento superior del LID, sin cambios (imagen 172 y 173). Superficies pleurales y pericardio sin alteraciones. Mínimo derrame pleural derecho. Crecimiento auricular izquierdo. Calcificaciones coronarias. Aorta y arteria pulmonar de calibre normal. Placas ateromatosas calcificadas en arco aórtico, aorta descendente, ramas aorticas abdominales y subclavia izquierda. No se observa adenopatías mediastínicas. Foco de enostosis en el pedículo derecho de T11. Fractura antigua del 9° arco costal derecho. Cambios postquirúrgicos en esófago distal. Quistes renales bilaterales.

IMPRESIÓN:
Nódulos pulmonares, de naturaleza indeterminada, sin cambios significativos. Ateromatosis aortica, coronarias y de ramas principales. Quistes renales bilaterales.